Tomografía computada de tórax
Antecedente clínico: Masa de recto operado. Elevado. Tráquea y bronquios permeables, de calibre normal. Leve enfisema pulmonar. Parénquima pulmonar sin focos de condensación ni nódulos sospechosos. No se observa derrame pleural. Grandes vasos del mediastino de trayecto normal. La aorta ascendente se observa levemente dilatada, mide 41 mm. Calcificaciones parietales aórticas y de arterias coronarias. Corazón de tamaño normal. No se observan linfonodos hiliares o mediastínicos aumentados de tamaño. No se definen lesiones óseas.
Impresión: Examen sin hallazgos sugerentes de diseminación de su enfermedad del tórax.